TC de tórax

Hallazgos:
Vía aérea principal permeable. Pequeño traqueocele posterior lateral derecho. No se observa imágenes de condensación. Tenues opacidades centrolobulillares y en vidrio esmerilado en la periferia del segmento posterior del lóbulo superior derecho. Escasas densidades irregulares corticales inespecificas en lóbulo medio lingula y lóbulos inferiores. Algunas imágenes quísticas pulmonares bilaterales, las mayores en el segmento medial del lóbulo medio de hasta 17 mm. Pequeños nódulos pulmonares bilaterales menores a 3 mm. No se observa derrame pleural. Grandes vasos mediastínicos de calibre conservado, con placas de ateroma parietales calcificadas aórticas y en arteria subclavia izquierda. Corazón de tamaño normal. Algunos linfonodos mediastínicos paratraqueales inferiores y paracardíacos derechos de hasta 8 mm.

Impresión:
Tenues opacidades en segmento posterior del lóbulo superior derecho, posiblemente de naturaleza inflamatoria. Pequeños quistes pulmonares que pueden corresponder a un hallazgo normal para la edad del paciente. Ateromatosis cálcica aórtica y de arteria subclavia izquierda.